Informe de TC de tórax

Hallazgos:
Tráquea y bronquios principales permeables. Divertículo traqueal, en aspecto posterolateral derecho de 14 mm. Extenso compromiso fibrótico asimétrico de predominio derecho, peribroncovascular y de lóbulos superiores, caracterizado por opacidades reticulares con cierto respeto cortical, bronquiectasias y bronquielectasias por tracción, sin panalización como rasgo predominante. También hay leve engrosamiento septal en lóbulos superiores y un tenue patrón de atenuación en mosaico en los lóbulos inferiores. Todas estas alteraciones permanecen estables respecto examen previo. No se observa derrame pleural. Calcificaciones parietales marginales en aorta y coronarias. Tronco de arteria pulmonar aumentado de calibre hasta 36 mm, también sin cambios. Linfonodos mediastínicos paratraqueales inferiores derechos de hasta 12 mm. Corazón de tamaño conservado, calcificación del anillo mitral. No se observa derrame pericárdico. Material de sutura en la periferia del lóbulo superior derecho. Esqueleto torácico sin lesiones traumáticas ni destructivas. Pequeña hernia hiatal por deslizamiento. Signos tomográficos de daño hepático crónico.

Impresión diagnóstica:
Enfermedad pumonar intersticial difusa con fibrosis, inconsistente con UIP, por sus características pudiera corresponder a una neumonitis por hipersensibilidad en etapa crónica. Dilatación de la arteria pulmonar. Ateromatosis aortica y coronaria. Pequeñas adenopatías mediastínicas derechas. Hernia hiatal.